TC de tórax

Hallazgos:
La evaluación del parénquima pulmonar está muy limitada en este estudio por artefacto de movimiento y adquisición en espiración, en estas condiciones se observa opacidades reticulares y áreas de atenuación en vidrio esmerilado en ambas bases, que pueden corresponder a hipoventilación. Tráquea y bronquios principales permeables. No se observan focos de condensación. Pleura y pericardio sin alteraciones. Corazón aumentado de tamaño. Grandes vasos mediastínicos de calibre y trayecto normales. Placas de ateroma parcialmente calcificadas en aorta y ramas supraaórticas. No se identifican linfonodos mediastínicos e hiliares mayores de 10 mm. No se identifican lesiones óseas destructivas. Sonda enteral avanzada infradiafragmática.

Impresión diagnóstica:
Examen muy limitado para la valoración del parénquima pulmonar, que no muestra hallazgos pulmonares de significado patológico específico. Cardiomegalia. Ateromatosis aórtica y de ramas supraaórticas.